Tomografía computada de tórax
Hallazgos: Examen técnicamente adecuado, con buena opacificación de la arteria pulmonar y sus ramas. No se observan defectos de llene en el árbol arterial pulmonar compatibles con trombos. Tronco de la arteria pulmonar de 34 mm de diámetro, sin cambios. Leve aumento de calibre de arterias segmentarias pulmonares. Cámaras cardiacas de tamaño conservado, con relación VD/VI < 1. Aorta de trayecto y calibre conservados, con escasas placas ateromatosas calcificadas. No se observan linfonodos mediastínicos aumentados de tamaño. Leve derrame pleural bilateral, mayor a derecha. Atelectasias pasivas subsegmentarias bibasales. Tráquea y bronquios principales permeables. No se observa imágenes de condensación ni nódulos sospechosos. Esqueleto torácico sin lesiones evidentes. Cambios degenerativos en la columna dorsal. Catéter venoso subclavio derecho, con extremo distal en la vena cava superior.
Impresión: Examen sin evidencias de tromboembolismo pulmonar. Aumento de calibre de la arteria pulmonar, sin cambios. Leve derrame pleural bilateral, mayor a derecha. Atelectasias subsegmentarias pasivas bibasales.